Informe de TC de tórax
Hallazgos: Arteria pulmonar permeable, adecuadamente contratada, de calibre normal, mide 24 mm a nivel del tronco. No se observan defectos de llenado sugerentes de tromboembolismo pulmonar. Aorta permeable, de calibre normal, con algunas placas ateromatosas en su pared. Corazón de tamaño normal. Calcificaciones en relación a arterias coronarias. No se observa derrame pericardico. No se observan adenopatías mediastínicas, Traquea y bronquios principales permeables. Opacidades de aspecto secuelar en lóbulo superior derecho. Bandas atelectásicas subsegmentarias en ambos lóbulos inferiores. Dos pequeños nódulos de 4 mm en segmentos posterior y ápicoposterior de lóbulos superiores. No se observa derrame pleural.
Impresión diagnóstica: Examen sin signos de tromboembolismo pulmonar. Ateromatosis calcica aortica y coronaria. Bandas atelectásicas subsegmentarias bibasales. Pequeños nódulos pulmonares de naturaleza indeterminada.